TC de tórax
Antecedentes clínicos: Cáncer unión-rectosigmoidea.
Descripción de hallazgos: Tráquea y bronquios principales permeables. Estructuras vasculares mediastínicas de trayecto y calibre normales. No se observa linfonodos mediastínicos aumentados de tamaño. Corazón de tamaño normal. Pericardio fino. Numerosos nódulos pulmonares de distribución aleatoria y diferentes tamaños. Los mayores se ubican en el lóbulo inferior y superior izquierdo y alcanzan diámetros de 19- 20 mm (imagen 180 y 153).
Impresión: Nódulos pulmonares bilaterales compatibles con metástasis.